Informe de TC de tórax

Hallazgos:
Vía aérea principal permeable. No se observa focos de condensación. Nódulos pulmonares bilaterales sólidos, de distribución aleatoria, de distintos tamaños, redondeados, en número mayor a 20, el de mayor tamaño en el segmento posterior del lóbulo superior derecho de 8 mm. No se observa derrame pleural. Grandes vasos mediastínicos de calibre normal, algunas calcificaciones parietales aórticas. Corazón de tamaño normal, mínima cantidad de líquido pericárdico. No se identificaron adenopatías ni lesiones óseas de carácter agresivo.

Impresión:
Nódulos pulmonares bilaterales, por su número y distribución considerar en el diagnóstico diferencial diseminación hematógena y enfermedad granulomatosa. Ateromatosis aórtica.